Informe de TC de tórax
Hallazgos: Contraste adecuado de la arteria pulmonar y sus ramas, defecto de llenado central en rama subsegmentaria medial del lóbulo medio, compatible con trombo. Tronco de la arteria pulmonar de calibre normal, mide 27 mm. Corazón aumentado de tamaño a expensas de las cavidades izquierdas y la aurícula derecha, no se observa derrame pericárdico. Aorta permeable, con placas de ateroma calcificadas y no calcificadas parietales, así como en troncos supraaórticos. Moderado a extenso derrame pleural bilateral con densidad de agua, sin signos de loculación. Catéter central periférico derecho con extremo distal en vena cava superior. No se observaron adenopatías. Vía aérea principal permeable, secreciones traqueales. Atelectasia parcial de los lóbulos inferiores. Engrosamiento del intersticio axial y opacidades en vidrio esmerilado parcheadas peribroncovasculares bilaterales. No se observa focos de condensación. Nódulo pulmonar sólido subpleural de 10 mm en el segmento anterior del lóbulo superior derecho y pequeña opacidad en vidrio esmerilado subpleural en el segmento medial del lóbulo medio, inespecíficas. Sin lesiones óseas de aspecto agresivo.
Impresión: Tromboembolismo pulmonar agudo subsegmentario del lóbulo medio, sin signos de sobrecarga ventricular derecha. Derrame pleural bilateral moderado a extenso. Signos de congestión pulmonar. Ateromatosis aórtica. Cardiomegalia.